TOMOGRAFÍA COMPUTADA DE TÓRAX

DESCRIPCIÓN DE HALLAZGOS:
Estomago ascendido, sin colecciones adyacentes, con cambios postquirúrgicos periesofagicas asociados. Prótesis in situ. Clips de sutura metálicos periesofagicos. Tubo endotraqueal con su extremo distal a 37 mm de la carina. Árbol tráqueo bronquial principal permeable. Dos tubos traqueales uno con su extremo distal en el vértice del pulmón derecho y el otro en el segmento superior del lóbulo inferior derecho. No se identifican focos de condensación. Atelectasia cicatricial del LM, con disminución del componente de condensación. Atelectasias subsegmentarias en ambos lóbulos inferiores y língula inferior. Disminución de los lóculos de derrame pleural derecho en el seno costofrenico posterior descritos en estudio anterior. Se ha retirado el catéter pig tail basal izquierdo. Disminución del derrame pleural izquierdo respecto a estudio previo. Neumotórax loculado en cisura menor. Pericardio sin cambios. Corazón de tamaño normal. Ateromatosis cálcica aórtica. Calcificaciones en anillo de válvula aórtica. Grandes vasos mediastínicos de calibre y trayecto normal. No se observa linfonodos mediastínicos aumentados de tamaño. Disminución del enfisema de partes blandas Sonda enteral avanzada a estomago

IMPRESIÓN:
Disminución importante de la colección mediastinica y de los lóculos pleurales.